Tomografía computada de tórax
Hallazgos: Examen técnicamente adecuado, con buena opacificación de la arteria pulmonar y sus ramas. Defecto de llene central y dilatación de rama para el segmento basal posterior del lóbulo inferior derecho compatible con trombo, con extensión ramas subsegmentarias. El tronco de la arteria pulmonar mide 20 mm. Cámaras cardiacas de tamaño conservado, con relación VD/VI menor a 1. Restantes vasos mediastínicos sin alteraciones. No se observa adenopatías mediastínicas. No se observa derrame pleural ni engrosamientos. Vía aérea principal permeable. No se observa focos de condensación, ni nódulos sospechosos. Banda atelectásica en el segmento medial del lóbulo medio. No se observan lesiones óseas destructivas.
Impresión: Tromboembolismo pulmonar segmentario del lóbulo inferior derecho de aspecto agudo, sin signos de sobrecarga ventricular derecha.